Descripción de hallazgos: Examen limitado por artefacto de movimiento respiratorio. Tráquea permeable. Secreciones en bronquio fuente izquierdo, bronquios segmentarios y subsegmentarios de lóbulo medio, língula y lóbulos inferiores. Múltiples opacidades nodulares centrolobulillares, la mayoría con distribución en “árbol en brote”, asociadas a pequeñas áreas de relleno alveolar y de vidrio esmerilado en el lóbulo medio, lóbulo superior izquierdo y lóbulos inferiores. No se identifica neumotórax ni derrame pleural. Corazón de tamaño normal. Pericardio sin alteraciones. Grandes vasos mediastínicos de calibre conservado. El tronco de la arteria pulmonar mide 28 mm. Linfonodos cervicales inferiores, mediastínicas prevasculares, paratraqueales superiores e inferiores bilaterales, subaórticas e hiliares izquierdas, que miden hasta 13 mm en la región paratraqueal inferior izquierda. Engrosamiento parietal difuso del esófago. Esqueleto óseo sin alteraciones.
Impresión: Hallazgos compatibles con bronquiolitis infecciosa. Adenopatías mediastínicas, cervicales inferiores e hiliares izquierdas. Engrosamiento parietal esofágico difuso.